TC de tórax
Hallazgos: Árbol tráqueo-bronquial principal permeable. Grandes vasos mediastínicos de trayecto y calibre normales. Calcificaciones parietales aorticas y de arteria subclavia izquierda. Nódulos de 5 mm, en la periferia del segmento superior de la língula (imagen 151, serie 2) y en el segmento superior del LII (imagen 109), sin cambios. Ya no están presentes los nódulos descritos en el LM y el LID, y uno en el lóbulo inferior izquierdo. Atelectasia subsegmentaria del lóbulo superior izquierdo. No se observa derrame pleural. No se observa linfonodos mediastínicos aumentados de tamaño. Corazón de tamaño normal. Superficie pericárdica sin alteraciones. Colapso y leve esclerosis de platillos vertebrales superiores T3 y T4.
Impresión diagnóstica: Pequeños nódulos pulmonares estables. Resolución de algunos nódulos visualizados en estudio anterior. Atelectasia del lóbulo superior izquierdo.